ANTECEDENTES CLÍNICOS:
Control cáncer testicular. Se cuenta con examen de marzo de 2017.

HALLAZGOS:
Vía aérea principal permeable. No se observa focos de condensación ni nódulos pulmonares mayores de 5 mm. No se identifica derrame pleural. Grandes vasos mediastínicos permeables y de calibre normal. Corazón de tamaño normal. Calcificaciones en arterias coronarias. No se observa adenopatías. No se observa lesiones óseas destructivas.

IMPRESIÓN:
Sin evidencias de diseminación secundaria. Ateromatosis coronaria.